TC de tórax
Hallazgos: Vía aérea central permeable. No se observan imágenes de condensación ni nódulos. No se observa derrame pleural ni neumotorax. Algunos linfonodos mediastínicos menores de 10 mm, pequeños linfonodos retrocrurales de 5 mm, sin cambios significativos respecto a estudio previo 2012. Corazón de tamaño normal. Grandes vasos mediastínicos de trayecto y calibre normal.
Impresión: Examen sin hallazgos de significado patológico.